HALLAZGOS: Tráquea y bronquios principales permeables. Engrosamiento bronquial difuso de mayor en lóbulos inferiores. No se identifican imágenes categóricas de condensación. Opacidades parenquimatosas bibasales, posiblemente atelectásicas. Moderado derrame pleural derecho y leve izquierdo, con densidad líquida, que limita la valoración del compromiso intersticial difuso en ambas bases pulmonares. En este contexto se observa la presencia de retículo de distribución subpleural bilateral determinado por compromiso intersticial ya conocido. Si bien se asocia la presencia de opacidades en vidrio esmerilado de similar distribución, algunas de ellas particularmente, en los segmentos posteriores del lóbulo superior derecho y en ambas bases pulmonares, así como el engrosaminto septal bilateral, podrían estar en contexto de congestión sobreagregada. Aparente engrosamiento pleural basal izquierdo, parcialmente evaluable en este estudio no contrastado. No identifico nódulos pulmonares mayores de 5 mm. Leve derrame pericárdico. Corazón de tamaño conservado. Calcificaciones en vasos coronarios. Grandes vasos mediastínicos de calibre y trayecto normales. El tronco de la arteria pulmonar mide 27 mm. Adenopatías mediastínicas prevasculares, paratraqueales derechas e hiliares bilaterales, estas últimas de mayor tamaño, con una hiliar derecha de hasta 14 mm que presenta pequeñas calcificaciones en su espesor. Esqueleto torácico sin lesiones de aspecto infiltrativo ni destructivo evidentes.
IMPRESIÓN DIAGNÓSTICA: Signos de enfermedad pulmonar intersticial, con hallazgos sugerentes de congestión pulmonar sobreagregada. Imprescindible evaluar adecuadamente una vez resuelto el cuadro agudo y el derrame pleural. Derrame pleural bilateral, siendo moderado a derecha. Aparente engrosamiento pleural izquierdo, que puede ser mejor caracterizado con el uso de contraste. Leve derrame pericárdico. Adenopatías mediastínicas e hiliares bilaterales. Ateromatosis de vasos coronarios.